TOMOGRAFÍA COMPUTADA DE TÓRAX

DESCRIPCIÓN DE HALLAZGOS:
Tubo endotraqueal a 10 mm de la carina. Árbol tráqueo-bronquial principal permeable. Reexpansión casi total del lóbulo superior izquierdo y parcial del lóbulo inferior izquierdo, persistiendo bandas atelectásicas. Ha aparecido un foco de condensación y atelectasia peribroncovascular en el lóbulo inferior derecho, principalmente en los segmentos basales. Leve aumento de las atelectasias subsegmentarias en los segmentos apical y posterior del lóbulo superior derecho. No se identifican nódulos pulmonares mayores a 3 mm. Leve derrame pleural bilateral, de mayor cuantía a izquierda. Grandes vasos mediastínicos de trayecto y calibre normal. No se observa linfonodos mediastínicos aumentados de tamaño. Corazón de tamaño normal. Persiste derrame pericárdico, con un bolsillo en la pared posterolateral de 16 mm, de leve menor cuantía que en el examen previo, Catéter yugular derecho con extremo en vena cava superior. Sonda enteral avanzada a estómago.

IMPRESIÓN:
Focos de condensación y atelectasia en LID. Reexpansión parcial pulmonar izquierda. Derrame pleural bilateral leve. Derrame pericárdico de leve menor cuantía que en examen previo. Tubo traqueal en posición baja.